Tomografía computada de tórax

Descripción de hallazgos:
La arteria pulmonar y sus ramas presentan adecuada opacificación tras la administración de medio de contraste. No se identifica defectos de llenado endoluminales sugerentes de trombos. La relación ventrículo derecho- izquierdo es menor a 1. El tronco de la arteria pulmonar mide 35 mm. de diámetro. Corazón aumentado de tamaño, con engrosamiento de la pared del ventrículo izquierdo de hasta 19 mm. No se identifica derrame pericardico. No se observa focos de condensación en ambos parénquimas pulmonares. Destaca engrosamiento septal bilateral de carácter liso asociado a la presencia de engrosamiento peribroncovascular con imágenes en manguito, leve derrame pleural bilateral y linfonodos mediastínicos levemente aumentados de tamaño, midiendo hasta 15 mm. de diámetro. Pequeño nódulo subpleural de 4 mm. de diámetro en lóbulo superior derecho.

Impresión:
Examen negativo para TEP. Los hallazgos descritos son compatibles con edema pulmonar agudo de origen cardiogénico. Signos de hipertensión pulmonar. Pequeño nódulo subpleural en el lóbulo superior derecho.